INFORME DE TC DE TÓRAX

DESCRIPCIÓN DE HALLAZGOS:
Árbol tráqueo-bronquial principal permeable. Placas calcificadas en las paredes aorticas Pequeño nódulo pulmonar apical derecho calcificado sin variaciones. No se observa derrame pleural. No se observa linfonodos mediastínicos aumentados de tamaño. Corazón de tamaño normal.

IMPRESIÓN:
Examen sin evidencias de extensión intratorácica de su enfermedad de base.